Tomografía computada de tórax
Hallazgos: Árbol traqueo bronquial principal permeable. Parénquima pulmonar sin focos de condensación. No se observa linfonodos mediastínicos mayores de 10 mm de diámetro en el eje menor. Grandes vasos mediastínicos de calibre normal permeables. Corazón de tamaño normal. Pequeño engrosamiento pleural diafragmatico a derecha de aspecto inespecifico. Nodulo tiroideo hipodenso de 9 mm en el lobulo derecho. Incidentalmente se observan cálculos calcificados en vesícula biliar.
Impresión: Nodulo tiroideo derecho. Colelitiasis.